TC de tórax
Hallazgos: Examen técnicamente adecuado, con buena opacificación de la arteria pulmonar y sus ramas. No se observan defectos de llene en el árbol arterial pulmonar compatibles con trombos. Tronco de la arteria pulmonar de 34 mm de diámetro. Cámaras cardiacas de tamaño conservado, con relación VD/VI < 1. Grandes vasos mediastínicos de calibre normal. Finas placas parietales calcificadas del arco aórtico. No se observan linfonodos mediastínicos aumentados de tamaño. Superficies pleurales y pericardio sin alteraciones significativas. Árbol traqueo-bronquial principal permeable. Fenómenos de hipoventilación basales posteriores bilaterales asociado a opacidades en vidrio esmerilado. Leve enfisema centroacinar bilateral y algunos quistes aéreos de hasta17 mm. No se observan sin imágenes de condensación ni nódulos sospechosos. Espondilosis dorsal. Esqueleto torácico sin lesiones traumáticas ni de aspecto agresivo.
Impresión: Examen sin evidencias de tromboembolismo pulmonar. Opacidades basales bilaterales inespecíficas. Dilatación del tronco de la arteria pulmonar. Leve enfisema centroacinar bilateral. Ateromatosis del arco aórtico. Espondilosis dorsal.